TC DE TÓRAX
DESCRIPCIÓN DE HALLAZGOS: Volúmenes pulmonares conservados. En el segmento anterior del lóbulo superior derecho se identifican pequeñas opacidades centrolobulillares, no asociadas a engrosamientos ni dilataciones de los bronquios adyacentes, hallazgos que pudieran traducir signos de bronquiolitis. El resto del parénquima pulmonar no presenta áreas de opacidades en vidrio esmerilado, nódulos ni masas intraparenquimatosas. Tráquea y bronquios fuentes de trayecto y calibre conservado. Corazón de tamaño conservado, con signos de hipertrofia ventricular izquierda. Grandes vasos de aspecto tomográfico habituales. No se identifican adenopatías mediastínicas, hiliares ni axilares. No hay signos de derrame pericárdico, derrame pleural ni neumotórax. Acentuada esclerosis de cuerpos vertebrales D3 y 4, signos de anquilosis de las articulaciones costovertebrales, asociado a leve aumento de partes blandas adyacentes.
IMPRESIÓN: Los hallazgos descritos en el parénquima pulmonar pudiesen estar en el contexto de bronquiolitis de origen infeccioso. Las alteraciones a nivel vertebral plantean una pelviespondilopatia como primera posibilidad diagnostica, correlacionar con RM previa. Signos de hipertrofia ventricular izquierda.